Antecedentes:
Neoplasia de colon operado. Control. Se compara con estudios previos, el último del mayo de 2018.

Hallazgos:
Tráquea y bronquios permeables. No se observan focos de condensación o nódulos sospechosos. Engrosamiento leve de paredes bronquiales y de septos interlobulillares de contorno liso y bien delimitado. Mínimo derrame pleural derecho. Aorta torácica y arteria pulmonar de calibre conservado. Aterosclerosis aórtica y coronaria. Corazón aumentado de tamaño a expensas de las aurículas. Linfonodos mediastínicos e hiliares levemente aumentados de tamaño, de hasta 10 mm, similar al estudio previo. Pequeña hernia hiatal. Cambios quirúrgicos de revascularización miocárdica. Estructura ósea sin lesiones destructivas. Suturas metálicas esternales.

Impresión diagnóstica:
Examen sin hallazgos sugerentes de diseminación en el tórax. Cardiomegalia. Signos de edema pulmonar intersticial. Mínimo derrame pleural derecho.